INFORME DE TC DE TÓRAX
HALLAZGOS: Árbol tráqueo-bronquial principal permeable. Grandes vasos mediastínicos de trayecto y calibre normal. Calcificaciones parietales del arco aórtico y de la coronaria izquierda Pulmones bien insuflados, sin imágenes de condensación ni nódulos. No se observa derrame pleural. No se observa linfonodos mediastínicos aumentados de tamaño. Calcificación paracardiaca de 5mm. Corazón de tamaño normal. Nódulo tiroideo derecho de 20mm. Quistes renales bilaterales.
IMPRESIÓN: Nódulo tiroideo derecho. Ateromatosis cálcica del arco aórtico y de arteria coronaria izquierda.